Informe de TC de tórax
Descripción de hallazgos: Árbol tráqueo-bronquial principal permeable. Tubo endotraqueal con extremo distal a 38 mm de la carina. Engrosamiento bilateral de las paredes bronquiales, más evidente en regiones pulmonares medias e inferiores. Opacidades parchadas en vidrio esmerilado en lóbulos superior derecho y medio asociadas a densidades centrolobulillares algunas con morfología en árbol en brote.. Focos de condensación en ambos lóbulos inferiores. No se observa cavitación. No se observa derrame pleural. No se observa linfonodos mediastínicos aumentados de tamaño. Corazón de tamaño normal. Grandes vasos mediastínicos de trayecto y calibre normales. Calcificaciones en pared aórtica. Vía venosa central subclavia derecha con extremo distal a nivel de unión de vena cava superior con aurícula derecha. Derivación ventrículo peritoneal en mitad izquierda de la pared toráxica.
Impresión: Los cambios descritos en el parénquima pulmonar son compatibles con neumonia multifocal